Informe de TC de tórax
Hallazgos: Árbol traqueo-bronquial principal permeable. Bronquiectasias cilíndricas y engrosamiento bronquial en lóbulo medio, en língula, lóbulo inferior izquierdo y lóbulos superiores, algunas de ellas con impactaciones mucosas en su interior, lo que se acompañan de leve disminución de volumen de dichos lóbulos. Estos hallazgos se asocian a la presencia de nódulos centrolobulillares en vidrio esmerilado, algunos con morfología de árbol en brote, de predominio en lóbulo inferior izquierdo y tenues opacidades en vidrio esmerilado peribroncovasculares. Pequeños focos de condensación periféricos en el segmento lateral del lóbulo medio. No se identifica engrosamiento ni derrame pleural. Tampoco hay signos de neumotórax. Corazón de tamaño normal. No se observa engrosamiento ni derrame pericárdico. Calcificaciones en arterias coronarias. Grandes vasos mediastínicos de trayecto y calibre conservados. No se visualizan adenopatías mediastínicas. Linfonodos hiliares derechos levemente aumentados de tamaño hasta 8 mm. Esqueleto torácico sin evidencia lesión ósea traumática ni destructiva. Nódulo hipodenso de aspecto quístico en el riñón derecho de 13 mm.
Impresión: Bronquiectasias y signos de bronquiolitis infecciosa bilateral. Ateromatosis coronaria.